Informe de TC de tórax
Hallazgos: Árbol traqueo-bronquial principal permeable. Pulmones adecuadamente insuflados, sin imágenes de condensación. Nódulo de 4 mm em el LM (img 216). En el segmento basal posterior derecho, se observa nódulo calcificado de 12 mm de diámetro mayor. Superficies pleurales y pericardio sin alteraciones. Corazón de tamaño normal. Grandes vasos mediastínicos de trayecto y calibre normales. Placas ateromatosas calcificadas del arco aortico. Se observa una adenopatía paraaortica izquierda de 10 mm de diámetro mayor. No se observan otros linfonodos mediastínicos aumentados de tamaño. Esqueleto torácico sin lesiones. Incidentalmente se aprecian múltiples lesiones hipodensas hepáticas, con realce periférico en fase arterial, la mayor de ellas mide 60 mm en el lóbulo hepático derecho.
Impresión: Nódulo pulmonar indeterminado del LM. Adenopatía paraaortica izquierda. Ateromatosis calcica aortica. Múltiples lesiones focales hepáticas, sugerentes de implantes secundarios.